TC DE TÓRAX

HALLAZGOS:
Árbol traqueo-bronquial principal permeable. Adyacente al esófago y posterior a la traque se identifica formación quística que impresiona estar comunicada a la tráquea, con escaso contenido mucoso en su interior. Focos de condensación del LID en segmento lingular y lóbulo medio, asociado a cavitaciones y a extenso compromiso de la vía aérea pequeña con nódulos centrolobulillares y árbol en brote bilateral. Superficies pleurales y pericardio sin alteraciones. Corazón de tamaño normal. Grandes vasos mediastínicos de trayecto y calibre normales. Adenopatía subaortica de hasta 10 mm de diámetro menor. Esqueleto torácico sin lesiones traumáticas ni infiltrativas evidentes.

IMPRESIÓN:
Extenso compromiso pulmonar de etiología infecciosa, que como primera posibilidad se debe considerar tuberculosis. Divertículo traqueal. Adenopatía subaórtica.